TOMOGRAFÍA COMPUTADA DE TÓRAX
HALLAZGOS: Árbol tráqueo-bronquial principal permeable. En situación paratraqueal derecha se observa una estructura redondeada de contenido aéreo de 14 x 29 mm en los diámetros transverso y longitudinal respectivamente compatible con divertículo traqueal Grandes vasos mediastínicos de trayecto y calibre normal. Pulmones bien insuflados, sin imágenes de condensación. Dos nódulos sólidos de 4 mm en el lóbulo superior izquierdo. Signos de artefacto por movimiento en ambos lóbulos inferiores. Engrosamiento pleural apical de aslecto secuelar. No se observa derrame pleural ni neumotórax. No se observa linfonodos mediastínicos aumentados de tamaño. Corazón de tamaño normal.
IMPRESIÓN: Pequeños nódulos sólidos en LSI.